Informe de TC de tórax
Descripción de hallazgos: Árbol traqueo-bronquial principal permeable. Atelectasia de segmentos basales posteriores de los lóbulos inferiores. No se observa imágenes de condensación. Nódulo sólido de 3 mm en el segmento posterior del LSD (imagen 105, serie 1). No se observa nódulos sospechosos. Superficies pleurales y pericardio sin alteraciones. Leve a moderado derrame pleural bilateral. Corazón de tamaño normal. Grandes vasos mediastínicos de trayecto normal, con opacificación parcial de la vena cava superior y numerosas colaterales en la pared torácica hacia el sistema ácigos, drenando a través de éste en la vena cava inferior. Placas mixtas en el arco aórtico y aorta descendente. No se observa linfonodos mediastínicos aumentados de tamaño. Esqueleto torácico sin lesiones infiltrativas evidentes, con alteración difusa de la densidad, compatible con compromiso secundario enfermedad renal crónica. Secuelas de fracturas costales bilaterales. No identifico fracturas costales de aspecto reciente Signos de edema para partes blandas de la pared toracoabdominal.
Impresión diagnóstica: Derrame pleural bilateral. Signos de trombosis de vena cava superior de aspecto crónico, según lo descrito. Pequeño nódulo pulmonar derecho de naturaleza indeterminada.